INFORME DE TC DE TÓRAX
DESCRIPCIÓN DE HALLAZGOS: Árbol tráqueo-bronquial principal permeable. Pulmones sin imágenes de condensación ni nódulos sospechosos. Escasas imágenes de enfisema. Opacidades en vidrio esmerilado centrolobulillar tenue bilateral. Bandas atelectásicas basales izquierdas. No se observa derrame pleural. Grandes vasos mediastínicos de trayecto y calibre normal. No se observa linfonodos mediastínicos aumentados de tamaño. Corazón de tamaño normal. Contenido denso en la vesícula que puede corresponder a litiasis.
IMPRESIÓN: Sin hallazgos sugerentes de enfermedad neoplásica. Leve enfisema y signos de bronquiolitis respiratoria.